Tomografía computada de tórax

Hallazgos:
Árbol traqueobronquial principal permeable. Pulmones adecuadamente insuflados. No se observan focos de condensación ni nódulos sospechosos. Los nódulos mencionados en tomografía previa, muchos de ellos con características de linfonodos, del segmento superior del lóbulo inferior izquierdo (Serie 3, Imagen 152), del segmento basal lateral izquierdo (Serie 3, Imágenes 210 y 218), del segmento basal posterior izquierdo (Serie 3, Imagen 194) y de la línugla (Serie 3, Imagen 152), no presentan cambios. Superficies pleurales y pericardio sin alteraciones. Corazón de tamaño normal. No se observa derrame pericárdico. Grandes vasos mediastínicos de calibre y trayecto normal. No se observan linfonodos aumentados de tamaño. Esqueleto torácico sin lesiones traumáticas ni destructivas.

Impresión:
Estudio sin evidencia de diseminación torácica del primario conocido.